Informe de TC de tórax

Descripción de hallazgos:
Tráquea y bronquios principales permeables y de calibre normal. Se observan varios nódulos pulmonares bilaterales, los de mayor tamaño ubicados en el segmento ántero-medial y lateral del lóbulo inferior izquierdo de 7 mm. No se observan focos de condensación. Banda atelectásica basal derecha. Superficies pleurales normales. Grandes vasos de configuración y calibre conservado. Corazón de tamaño normal. No se observan linfonodos hiliares o mediastínicos aumentados de tamaño. Glándulas suprarrenales normales.

Impresión:
Sin hallazgos sugerentes de vasculitis. Pequeños nódulos pulmonares bilaterales de naturaleza indeterminada.